Tomografía computada de tórax
Hallazgos: Árbol traqueo bronquial permeable. A nivel del segmento apicoposterior, hacia la periferia de observa un pequeño nódulo de 2 mm. No se evidencia derrame pleural ni neumotórax. Grandes vasos mediastínicos y sus principales ramas de características conservadas. Se observa ateromas calcificados a nivel de aorta descendente. Cámaras cardíacas de amplitud normal. No se evidencian linfonodos mediastínicos ni hiliares aumentados de tamaño. Catéter con reservorio que ingresa a nivel de vena subclavia izquierda con extremo distal a nivel de vena cava superior.
Impresión: Nódulo pulmonar de naturaleza indeterminada. Ateromatosis aortica.